INFORME DE TC DE TÓRAX
HALLAZGOS: Tráquea y bronquios de calibre normal, permeables. Pequeñas impactaciones mucosas bronquiolares. Leve enfisema paraseptal pulmonar. No se identifica áreas de condensación ni nódulos de morfología sospechosa. Pequeñas densidades peribronquiolares en vidrio esmerilado en el segmento apical del lóbulo superior derecho.. Líquido pleural laminar a izquierda. Corazón de tamaño normal. Infiltración adiposa septal ventricular derecha subendocárdica. Stent coronario derecho. Arteria pulmonar y aorta de calibre normal, con placas de ateroma calcificadas en las paredes aórticas. No se identifica adenopatías en mediastino. Glándula tiroides con nódulos a derecha, uno de ellos calcificado. No se identifica lesiones óseas destructivas. Cambios degenerativos de la columna dorsal. Aumento del tamaño del bazo, mide 17 cm. Imágenes hipodensas hepáticas y en cortezas renales bilaterales, de aspecto quístico. Atrofia renal derecha.
IMPRESIÓN: Mínimo compromiso inflamatorio de la vía aérea pequeña en el lóbulo superior derecho. Leve enfisema pulmonar. Ateromatosis aórtica. Nódulos tiroideos. Líquido laminar pleural izquierdo. Esplenomegalia.